Descripción de hallazgos: Árbol tráqueo-bronquial principal permeable. Moderado enfisema centrolobulillar bilateral, de mayor cuantía hacia los segmentos superiores, algo más extenso que en examen previo. También se observan algunas áreas de enfisema paraseptal en los segmentos superiores. Atelectasia parcial del segmento posterior del lóbulo inferior derecho y del segmento lingular inferior del lóbulo superior izquierdo. Los cambios cicatriciales en el segmento ápico-posterior del lóbulo superior izquierdo no presentan cambios significativos. No se observa nódulos mayores a 4 mm. No se observa derrame pleural ni neumotórax. Corazón de tamaño normal. No se observa derrame pericárdico. El tronco de la arteria pulmonar mide 29 mm. La aorta ascendente mide 35 mm y la descendente mide 29. Placa de ateroma calcificado en la aorta descendente, su cayado y en arterias coronarias. No se observa linfonodos hiliares ni mediastínicos aumentados de tamaño. Las calcificaciones en el lóbulo tiroideo derecho no presentan variaciones. Leve acuñamiento del cuerpo vertebral T8. No se observa otras lesiones traumáticas ni destructivas en el esqueleto torácico.
Impresión: Moderado enfisema pulmonar de predominio centro-lobulillar. Atelectasias parciales basal derecha y lingular inferior. Cambios cicatriciales del lóbulo superior izquierdo, sin cambios. Leve acuñamiento del cuerpo vertebral T8.